Descripción de hallazgos: No se observan defectos de llene en el árbol arterial pulmonar compatibles con trombos. El tronco de la arteria pulmonar mide 33 mm de diámetro. Cámaras cardíacas de tamaño conservado, con relación VD/VI <1. Exceptuando la arteria pulmonar, resto de grandes vasos mediastínicos de calibre y trayecto conservado. Placas de ateroma calcificadas en aorta. Linfonodos mediastínicos e hiliares menores a 10 mm en su eje menor. Disminución de volumen de ambos pulmones. Ambos lóbulos pulmonares inferiores presentan atelectasias, de mayor tamaño a izquierda, comprometiendo la mayor parte del LII. Derrame pleural bilateral de leve cuantía, mayor a izquierda. Pericardio normal. Esqueleto torácico sin lesiones infiltrativas ni traumáticas evidentes. Nódulo tiroideo izquierdo heterogéneo, parcialmente intratorácico, mide 22 mm de diámetro.
Impresión: Examen sin evidencias de tromboembolismo pulmonar. Aumento de calibre del tronco de la arteria pulmonar, sugerente de hipertensión pulmonar. Atelectasias bilaterales, comprometiendo la mayor parte del lóbulo inferior izquierdo. Derrame pleural bilateral de leve cuantía, mayor a izquierda. Ateromatosis aórtica. Nódulo tiroideo izquierdo.